Tomografía computada de tórax

Hallazgos:
Árbol tráqueo-bronquial principal permeable. No se observa focos de condensación. No han aparecido nódulos pulmonares sospechosos. Nódulo calcificado en segmento basal posterior del lóbulo inferior izquierdo, benigno (imagen 253). Superficies pleurales y pericardio sin alteraciones. Corazón de tamaño normal. Persiste sin cambios significativos de la vena levocardinal que conecta una vena cava superior izquierda con las venas de drenaje del lóbulo superior izquierdo y luego a través de la vena pulmonar superior izquierda también con la aurícula izquierda. Restantes grandes vasos mediastínicos de calibre normal. No se observan linfonodos hiliares ni mediastínicos aumentados de tamaño. Esqueleto torácico sin lesiones óseas traumáticas ni infiltrativas evidentes.

Impresión:
Estudio sin evidencia de diseminación torácica. Vena levocardinal, sin cambios.